Hallazgos:
Estudio técnicamente adecuado, con contraste óptimo a nivel de arteria pulmonar y ramas principales. No se observan defectos de llene sugerentes de trombos. Grandes vasos mediastínicos de calibre normal, la aorta ascendente mide 23 mm y el tronco de la arteria pulmonar 21 mm. Cámaras cardiacas de tamaño normal, sin desviación de septo y con relación VD/VI menor a 1. Árbol tráqueo-bronquial principal permeable. Atelectasias subsegmentarias bibasales posteriores. Derrame pleural laminar bilateral, de predominio derecho. No se observa linfonodos mediastínicos aumentados de tamaño. Nódulo tiroídeo izquierdo, mal definido, de 6 mm. Esqueleto óseo torácico sin lesiones destructivas. Hernia hiatal por deslizamiento.

Impresión diagnóstica:
Examen sin evidencias de tromboembolismo pulmonar. Atelectasias subsegmentarias bibasales. Derrame pleural laminar bilateral. Nódulo tiroídeo izquierdo.